Hallazgos:
Árbol traqueo bronquial principal permeable. Finas bandas atelectasicas bibasales. No se observa focos de condensacion. Pequeños quistes con contenido aéreo en el segmento superior del lóbulo inferior izquierdo, sin significado patológico de importancia. No observo derrame pleural. No observo neumotórax. Aorta y arteria pulmonar de calibre normal. Corazón de tamaño normal. No hay derrame pleural ni pericárdico.

Impresión diagnóstica:
Examen sin hallazgos de significado patológico.